Informe de TC de tórax

Hallazgos:
Extenso compromiso neoplásico del ápex del pulmón izquierdo, con invasión de las partes blandas y óseas de la pared torácica (primera y segunda costilla) en toda su circunferencia, extendiéndose hacia fosa supraclavicular y axilar ipsilateral e incluso con leve compromiso intraraquídeo, sin aparente compresión medular actual. Hay adenopatías axilares, supra e infraclaviculares y cervicales inferiores izquierdas que tienden a formar conglomerados de hasta 4,5 cm, adyacentes a la lesión principal. El compromiso neoplásico alcanza también el mediastino y lo invade en forma difusa, envolviendo las estructuras vasculares, bronquiales y reemplazando el tejido adiposo. Produce obstrucción subtotal del bronquio fuente izquierdo. Además se observan algunas adenopatías mejor delimitadas en la región superior y subcarinal. La vena subclavia izquierda no se delimita y parece estar trombosada. Corazón de tamaño normal. Leve a moderado derrame pericárdico. Enfisema pulmonar centrolobulillar y paraseptal moderado, de predominio en lóbulos superiores asociado a fibrosis en los lóbulos inferiores. Dos nódulos pulmonares derechos en el lóbulo medio de 6 y 7 mm y un nódulo con calcificación central en el lóbulo superior de 8 mm. Dos nódulos subpleurales izquierdos, de hasta 12 mm, probablemente secundarios. Derrame pleural izquierdo laminar. Aorta torácica de calibre conservado con placas ateromatosas. Existe lesión tumoral circunferencial en el arco aórtico y vasos supraaórticos, sin trombosis ni oclusiones evidentes. El esófago en el tercio medio contacta con compromiso neoplásico del mediastino. Espondilosis y discopatías degenerativas multisegmentarias. No se observa lesiones óseas destructivas de la columna dorsal. Nódulos suprarrenales bilaterales, de 26 mm a derecha y 21 mm a izquierda, de aspecto secundario.

Impresión:
Lesión tumoral apical izquierda, con avanzada invasión local, adenopatías axilares, supraclaviculares y cervicales inferiores ipsilaterales. Extensa invasión neoplásica mediastínica. Nódulos suprarrenales bilaterales, posiblemente secundarios. Leve a moderado derrame pericárdico. Enfisema pulmonar asociado a fibrosis basal.